Tomografía computada de tórax

Hallazgos:
Examen técnicamente adecuado, con buena opacificación de la arteria pulmonar y sus ramas. No se observan defectos de llene en el árbol arterial pulmonar compatibles con trombos. Tronco de la arteria pulmonar de 26 mm de diámetro. Cámaras cardiacas de tamaño conservado, con relación VD/VI < 1. Calcificaciones en vasos coronarios. Aorta torácica ascendente de calibre límite normal, mide hasta 40 mm. Restantes segmentos de la aorta torácica de calibre normal. Presenta algunas placas ateromatosas calcificadas parietales. Troncos vasculares supraaórticos de configuración habitual, con algunas calcificaciones en sus orígenes. No se observan linfonodos mediastínicos aumentados de tamaño. Superficies pleurales y pericardio sin alteraciones. Árbol traqueo-bronquial principal permeable. Pulmones sin imágenes de condensación ni nódulos sospechosos. Bandas atelectásicas en lóbulo medio, língula y ambos lóbulos inferiores. Atelectasia parcial del segmento basal medial del lóbulo inferior derecho de aspecto cicatricial, asociado a bronquiectasias y una imagen quística aérea de 12 mm. Cambios degenerativos en esqueleto torácico dorsal. Dilatación esofágica leve.

Impresión:
Examen sin evidencias de tromboembolismo pulmonar. Ateromatosis aortocoronaria y de vasos supraaórticos.